Informe de TC de tórax
Descripción de hallazgos: Vía aérea principal permeable. Extensos focos de condensación y vidrio esmerilado peribroncovasculares que comprometen todos los lóbulos, mayor hacia las bases. Leve engrosamiento septal liso pulmonar bilateral. Derrame pleural laminar derecho. Pequeño calibre de las venas subclavia, yugular y braquiocefálica izquierdas, con desarrollo de numerosas colaterales venosas en el mediastino superior y la pared torácica a izquierda. Arteria pulmonar y aorta permeables y de calibre normal. Corazón de tamaño normal, con calcificaciones en el anillo mitral. No se observa derrame pericárdico. No se identificaron adenopatías mediastínicas, pequeñas adenopatías axilares izquierdas. Catéter central periférica izquierdo con extremo distal en vena cava superior. No se observaron lesiones óseas de carácter destructivo.
Impresión: Extenso compromiso alveolar multifocal bilateral, que puede corresponder a hemorragia alveolar o ser de origen infeccioso. Derrame pleural laminar derecho. Signos de trombosis venosa crónica yugular, subclavia y braquiocefálica izquierdas.